Informe de TC de tórax

Descripción de hallazgos:
Árbol traqueo-bronquial principal permeable, con engrosamiento de las paredes bronquiales y algunas impactaciones mucosa en la periferia sin cambios. Bronquiectasias cilíndricas en el segmento anterior del lóbulo superior derecho sin variación. Han ha aparecido nodulillos centrolobulillares con impactaciones mucosas en el segmento posterior del lóbulo superior derecho, algunos con morfología en "árbol en brote". No se observa focos de condensación. Material de sutura en la periferia del lóbulo inferior derecho, ya no visible el nódulo antes descrito del segmento superior, banda atelectásica periférica asociada. El resto de los nódulos pulmonares bilaterales descritos, todos menores de 5 mm, sin cambios en su morfología ni tamaño. Patrón de atenuación en mosaico bilateral, más acentuado en las bases, sin cambios. Atelectasias subsegmentarias en lóbulo medio, língula y LII sin cambios. Superficies pleurales y pericardio sin alteraciones. Corazón de tamaño normal. Grandes vasos mediastínicos de trayecto y calibre normales. Discreta dilatación de arterias bronquiales. No se observa linfonodos mediastínicos aumentados de tamaño. Esqueleto torácico sin lesiones destructivas ni infiltrativas evidentes. Nódulos tiroídeos hipodensos en el lóbulo izquierdo sin cambios.

Impresión:
Signos de bronquiolitis infecciosa del lóbulo superior derecho. Cambios postquirúrgicos en el lóbulo inferior derecho en relación a resección de nódulo. Restantes nódulos sin variaciones. Enfermedad de la vía aérea caracterizada por bronquiectasias y patrón en mosaico, sin cambios. Nódulos tiroideos.